Informe de TC de tórax
Hallazgos: Tronco de la arteria pulmonar y sus ramas adecuadamente opacificadas tras la administración de medio de contraste. No se identifican defectos de llenado endoluminales en las ramas lobares o segmentarias de las arterias pulmonares. La arteria pulmonar mide 25 mm de diámetro. La relación ventrículo derecho - ventrículo izquierdo es menor a 1. Aorta y vena cava superior permeables. Linfonodo de 11 mm. paratraqueal inferior derecho. Corazón levemente aumentado de tamaño. No se observa derrame pericárdico. Leve derrame pleural bilateral mayor a derecha, asociado a atelectasia pasiva basal posterior bilateral. Cicatriz mamaria derecha con retracción de la piel y clips quirúrgicos metálicos. Hernia hiatal por deslizamiento.
Impresión diagnóstica: Examen negativo para tromboembolismo pulmonar. Leve derrame pleural. Cardiomegalia. Hernia hiatal por deslizamiento.